Tomografía computada de tórax
Hallazgos: Árbol tráqueo-bronquial principal permeable. Como variante anatómica se identifica bronquio traqueal para el segmento apical del LSD Grandes vasos mediastínicos de trayecto y calibre normal. Pulmones bien insuflados, sin sombras de condensación ni nódulos. No se observa derrame pleural. No se observa linfonodos mediastínicos aumentados de tamaño. Corazón de tamaño normal.
Impresión diagnóstica: Examen sin hallazgos patológicos.